TC DE TÓRAX

HALLAZGOS:
Examen técnicamente adecuado, con buena opacificación de la arteria pulmonar y sus ramas. No se observan defectos de llene en el árbol arterial pulmonar compatibles con trombos. Tronco de la arteria pulmonar de 26 mm de diámetro. Cámaras cardiacas de tamaño conservado, con relación VD/VI < 1. Grandes vasos mediastínicos calibre y trayecto conservados. Ateromatosis parcialmente calcificada aórtica con extensión hacia los vasos supraaórticos. No se observan linfonodos mediastínicos aumentados de tamaño. No se observa derrame pleural ni pericárdico. Árbol traqueo-bronquial principal permeable. Quiste pulmonar en segmento basal posterior derecho. Opacidades en vidrio esmerilado, con patrón en mosaico bilaterales, prominente en el segmento apical del lóbulo superior derecho y segmentos basales del mismo lado, asociado a engrosamiento de las paredes bronquiales y nódulos en morfología en árbol en brote. Poco de condensación con signos de broncograma aéreo en el segmento anterior del lóbulo superior izquierdo. Se observan nódulos mayores 5 mm. Espondilosis dorsal multisegmentaria.

IMPRESIÓN DIAGNÓSTICA:
Examen sin evidencia tromboembolismo pulmonar. Opacidades en vidrio esmerilado bilaterales, con patrón en mosaico, asociado a engrosamiento de las paredes bronquiales y foco de condensación del lóbulo superior izquierdo, lo que podría estar en contexto de cuadro inflamatorio - Infeccioso. Ateromatosis cálcica aórtica y hacia los vasos supraaórticos.